TOMOGRAFÍA COMPUTADA DE TÓRAX
HALLAZGOS: Árbol traqueo-bronquial principal permeable. Engrosamiento bronquial difuso y bronquiectasias cilíndricas bilaterales de predominio en lóbulos inferiores. No se observa imágenes de condensación. Pequeño nódulo sólido subpleural de 4 mm y de morfología poligonal en el superior derecho (Imagen 127), que puede corresponder a un linfonodo intrapulmonar. También se identifican en el segmento lateral del lóbulo medio otros tres pequeños nódulos subpleurales de similares características que miden hasta 5 mm (imagen 174). Nódulo calcificado en lóbulo inferior derecho, benigno. Bula apical derecha de 29 mm. Corazón de tamaño normal. Pericardio sin alteraciones. No se observa derrame pleural. Grandes vasos mediastínicos de calibre y trayecto conservados. No se observa linfonodos mediastínicos aumentados de tamaño. Esqueleto torácico sin lesiones traumáticas ni infiltrativas evidentes. La glándula tiroides se encuentra aumentada de tamaño a expensas del lóbulo derecho que presenta un nódulo heterogéneo predominantemente hipodenso de hasta 25 mm.
IMPRESIÓN: Pequeños nódulos pulmonares subpleurales derechos. Bronquiectasias bilaterales de predominio en lóbulos inferiores. Nódulo tiroideo derecho.